Descripción de hallazgos:
Examen limitado por artefacto de movimiento. En éstas condiciones, el árbol traqueo-bronquial principal se aprecia permeable, con escasas secreciones traqueales. No se identifican focos de condensación. Áreas de hipoventilación en zona de declive. Nódulos sólidos, uno subpleural de 4 mm en el segmento basal anteromedial del lóbulo inferior izquierdo (imagen 224) y cisurales izquierdos de hasta 5 mm (imagen 162, 168 y 190) Superficies pleurales y pericardio sin alteraciones. Corazón de tamaño normal. Calcificaciones coronarias y en la válvula aórtica. Grandes vasos mediastínicos de trayecto y calibre normales. Ateromatosis aórtica. No se observan linfonodos mediastínicos aumentados de tamaño. Fracturas en el 3° y 4° arcos costales anteriores derechos. Pequeña hernia paraesofágica

Impresión diagnóstica:
Nódulo pulmonar subpleural, indeterminado, y cisurales. Ateromatosis aórtica y calcificaciones coronarias y de la válvula aórtica. Pequeña hernia para esofágica.